Informe de TC de tórax
Hallazgos: Vía aérea principal permeable. Algunos micronódulos en las cisuras, especialmente a derecha y en relación a los ejes broncovasculares de los lóbulos inferiores, mayor a izquierda. Pequeña opacidad alveolar subpleural en el segmento apical del lóbulo superior derecho, inespecífica. Imágenes aisladas enfisema centrolobulillar. No se observa derrame pleural. Grandes vasos mediastínicos permeables. Corazón de tamaño normal, no se observa derrame pericárdico. Adenopatías que comprometen los grupos mediastínicos prevascular izquierdo, paratraqueales superiores e inferiores bilaterales, subaórticas, subcarinales, paraesofágicas e hiliares bilaterales, bastante simétricas, las de mayor tamaño en la región subcarinal, alcanzando los 30 mm de diámetro menor, estas adenopatías presentan densidad homogénea y determinan leve disminución de calibre de las ramas principales de la arteria pulmonar y de los bronquios fuentes. Linfonodos cervicales inferiores, levemente aumentados de tamaño. Esqueleto torácico sin lesiones infiltrativas o traumáticas.
Impresión: Adenopatías mediastínicas e hiliares bilaterales asociadas a algunos micronódulos bilaterales con distribución perilinfática, hallazgos compatibles con el diagnóstico de referencia de sarcoidosis.